Tomografía computada de tórax
Descripción de hallazgos: Arbol tráqueo bronquial principal permeable. No se observan focos de condensación. No se observa nódulos pulmonares. Ascenso gástrico retroesternal. No se observa colecciones líquidas en mediastino. No se observa linfonodos mediastínicos aumentados de tamaño. Cámaras cardíacas de tamaño normal. Estructuras vasculares mediastínicas sin alteraciones salvo algunas placas calcificadas en las paredes aórticas. Discreta enfermedad en cuña de la décima vértebra dorsal por aplastamiento de su plataforma superior. Catéter de quimioterapia con su extremo distal en vena cava superior.